TOMOGRAFÍA COMPUTADA DE TÓRAX
HALLAZGOS: Compromiso enfisematoso extenso en ambos pulmones con bulas, la mayor de ellas de 12 x 4 cm. ubicada en el pulmón derecho, sin variación significativa al comparar con estudio anterior. También persisten dilataciones bronquiales en ambos pulmones con imágenes de impactación mucosa de la vía aérea distal. En el lóbulo inferior izquierdo se visualiza una pequeña condensación peribronquial de morfología nodular en el segmento lateral que mide 10 mm. de diámetro. No se observa derrame pleural. Grandes vasos de configuración normal. Corazón de tamaño normal. Pequeña hernia hiatal.
IMPRESIÓN: Enfisema pulmonar y secuelas de tuberculosis. Pequeño foco de condensación en el lóbulo inferior izquierdo.